Descripción de hallazgos:
Árbol traqueo bronquial principal permeable. En el parénquima pulmonar se observa opacidades parchadas en ambos lóbulos inferiores, de opacidad en vidrio esmerilado asociado a septos engrosados, no se observa áreas de panalización ni bronquiectasias por tracción. Escasas formaciones quísticas subpleurales. Derrame pleural izquierdo de leve cuantía. En el mediastino se observa abundantes linfonodos en la región subacarinal, de hasta 8 mm de diámetro menor. El corazón se observa aumentado de tamaño, signos de una cirugía de revascularizaciòn miocárdica. No observo engrosamiento del pericardio ni calcificaciones a este nivel. Los cortes que incluyen abdomen muestran una densidad hepática espontánea dentro de lo normal. La arteria pulmonar es de calibre normal. Calcificaciones en la aorta. En el lóbulo superior izquierdo se ve una opacidad pulmonar parenquimatosa de 2,3 x 1,2 cm alargada, adyacente al trayecto de LIMA, probablemente post quirúrgica.

Impresión diagnóstica:
Los hallazgos descritos a nivel del parénquima pulmonar son sugerentes de edema intersticial. Banda parenquimatosa densa izquierda de aspecto post quirúrgico. Derrame pleural bilateral de leve cuantía.